Tomografía computada de tórax
Hallazgos: Presencia de gran masa mediastínica conocida ocupando la mayoría del hemitorax izquierdo, de contornos bien delimitados, y aspecto heterogéneo, con algunas áreas densas e imágenes vasculares en su interior, la cual ha aumentado de tamaño en forma significativa, midiendo 12,2 x 14,1 x 21 cm (antes 8,6 x 11,4 x 12,5 cm). Esta masa contacta y desplaza en sentido anterior el mediastino, comprimiendo particularmente el corazón, que presenta disminución de tamaño de ambos ventrículos. Comprime además el tronco principal y rama izquierda de la arteria pulmonar, bronquio principal ipsilateral y aorta descendente, además del segmento anterior y lingular del LSI y LII. No ha aumentado de tamaño la lesión paracardíaca, medía 24 mm en el estudio anterior y mide 42 mm en este control. Adecuada opacificación de la arteria pulmonar y sus ramas. Defecto de lene lineal en la arteria para el LID. Tronco de la arteria pulmonar de 19 mm de diámetro. Arterias bronquiales prominentes de hasta 3 mm. de diámetro. No se observan linfonodos mediastínicos aumentados de tamaño. Pequeños nódulos de predominio periférico, algunos de ellos con halo en vidrio esmerilado, el mayor de 7 mm. distribuidos en todo el campo pulmonar derecho, no presentes en examen previo. Aumento de atenuación en vidrio esmerilado de distribución centrolobulillar en el pulmón derecho. Banda parenquimatosa retráctil asociada a bronquiectasias por tracción aislada en segmento apicoposterior de LSI. No se observa derrame pleural. Esqueleto torácico sin lesiones óseas destructivas.
Impresión: Pequeño trombo crónico en el LID. Gran masa mediastinica izquierda, de mayor tamaño respecto a examen previo. Aumento de tamaño de adenopatía paracardiaca izquierda. Atelectasia del pulmón izquiero, mayor en el lóbulo inferior. Nódulos periféricos pulmonares derechos no presentes en examen previo, que pueden ser de origen inflamatorio.